Descripción de hallazgos: Árbol traqueo bronquial principal permeable. En este control han aparecido otros nódulos pulmonares sólidos bilaterales, con distribución al azar. Los ya conocidos han aumentado de tamaño, por ejemplo, el nódulo del segmento lateral del LID, actualmente mide 12 mm y en el control previo medía 10 mm (imagen 167). También se observa cavitación de algunos nódulos, como uno sólido que medía 3 mm en el segmento posterior del LID, y ahora mide 7 mm y se ha cavitado (imagen 162). El nódulo de mayor tamaño mide hasta 18 mm en su eje mayor y se encuentra ubicado en el segmento apical del LSD (imagen 84). Pequeño engrosamiento pleural focal izquierdo a nivel del octavo arco costal posterior, no visualizado en estudio previo. No se observa derrame pleural. Corazón de tamaño normal. Pericardio sin alteraciones. Grandes vasos mediastínicos son de trayecto y calibre normales. La adenopatía retrocrural derecha conocida, es de mayor tamaño, midiendo 11 mm en este control (previo 9 mm). Adenopatía hiliar derecha, sin cambios significativos. Vértebra en marfil del cuerpo vertebral de C7 que impresiona corresponder a una localización secundaria, no presenta cambios significativos.
Impresión: Progresión de la enfermedad pulmonar metastásica, traducida en aparición de nuevos nódulos, aumento de tamaño de los ya conocidos y aumento de tamaño de la adenopatía retrocrural derecha. Pequeño engrosamiento pleural focal izquierdo, de naturaleza indeterminada. Vértebra en marfil del cuerpo vertebral de C7, sin cambios significativos respecto a estudio previo.